Tomografía computada de tórax

Hallazgos:
Árbol traqueo-bronquial principal permeable. Persisten nódulos pulmonares, sin cambios respecto a exámenes previos, el mayor de ellos ubicado en el segmento posterior del LID, mide 9 mm. Engrosamiento pleural apical bilateral de aspecto residual. Pericardio sin alteraciones. Corazón de tamaño normal. Grandes vasos mediastínicos de trayecto y calibre normales. El tronco de la arteria pulmonar mide 21 mm. . No se observan linfonodos mediastínicos aumentados de tamaño. Foco esclerótico en arco posterior de quinta costilla izquierda. Reservorio de quimoterapia en pared torácica izquierda con su extremo distal en vena cava superior

Impresión:
Nódulos pulmonares sin cambios de tamaño respecto a examen previo.